Descripción de hallazgos:
Árbol traqueo-bronquial principal permeable. Pulmones sin imágenes de condensación ni nódulos sospechosos. Bandas atelectásicas lingular y basal izquierda. No se identifica derrame pleural ni neumotórax. Corazón de tamaño normal. Pericardio sin alteraciones. Grandes vasos mediastínicos de trayecto y calibre normales. No se observan linfonodos mediastínicos aumentados de tamaño. Esqueleto torácico sin lesiones óseas traumáticas ni destructivas. Próstesis esófago-yeyunal sin áreas de estenosis ni masas circundantes evidentes.

Impresión:
Examen sin evidencias de diseminación torácica de primario conocido.